Tomografía computada de tórax

Hallazgos:
Aorta ascendente, arco aórtico y aorta descendente de calibre y trayecto normal, sin hematomas, estenosis, flaps de disección, trombos ni placas ateromatosas. Se identifica algunas placas parietales calcificadas en aorta abdominal y calcificaciones en ligamento arterioso. En el origen de la arteria subclavia izquierda, se identifica una placa hipodensa no calcificada de 18 mm de extensión que determina estenosis cercana al 70%, y que no compromete el origen de la arteria vertebral izquierda. El resto de los vasos supraaórticos de calibre y trayecto normales, sin placas ateromatosas ni estenosis. Árbol traqueo-bronquial principal permeable. Algunas impactaciones mucosas bronquial asilada para segmento apical de lóbulo superior izquierdo. Nódulos calcificados bilaterales de hasta 5 mm, benignos. No se observa otros nódulos ni imágenes de condensación. Finas opacidades pleuroparenquimatosas subpleurales basales, inespecíficas. Corazón de tamaño normal. Pericardio sin alteraciones. No se observa linfonodos mediastínicos aumentados de tamaño. Algunos se encuentran calcificados. Esqueleto torácico sin lesiones traumáticas ni infiltrativas evidentes. Leve ascenso del hemidiafragma izquierdo. Hernia hiatal y clips quirúrgicos en lecho vesicular.

Impresión:
Enfermedad ateromatosa en el origen de la arteria subclavia izquierda que determina estenosis moderada a severa.